Informe de TC de tórax
Hallazgos: Tráquea y bronquios principales permeables. Campos pulmonares sin imágenes de condensación. Persisten los dos nódulos paracisurales en los segmentos basal anteromedial del LII, sin cambios. No se identifican otros nódulos mayores de 3 mm. Bronquiectasias cilíndricas y quísticas en los segmentos basal medial del lóbulo inferior derecho, língula y segmentos basales izquierdos, sin variaciones significativas. Persisten atelectasias subsegmentarias del LM y língula. Corazón de tamaño normal. Pericardio y superficies pleurales sin alteraciones. No se observa derrame pleural ni neumotórax. Grandes vasos mediastínicos de calibre y trayecto normal. No se observan linfonodos mediastínicos aumentados de tamaño. Esqueleto torácico sin lesiones traumáticas o infiltrativas evidentes. Pequeño nódulo tiroideo izquierdo hipodenso de 6 mm.
Impresión diagnóstica: Examen sin variaciones significativas.